Informe de TC de tórax
Hallazgos: Arbol traqueo-bronquial principal permeable. Numerosos focos de condensación de distribución periférica y peribroncovascular en ambos lóbulos inferiores lóbulo medio y língula, con compromiso perilobulillar en algunas zonas, asociado a áreas de atenuación en vidrio esmerilado y focos de reticulo intralobulillar con bronquiolectasias aisladas. Superficie pleural y pericárdica sin alteraciones. Silueta cardíaca de tamaño normal. Grandes vasos mediastínicos son de trayecto y calibre conservado. Aorta ascendente mide 33 mm y la descendente 28 mm y el tronco de la pulmonar 24 mm. Presenta algunas calcificaciones parietales calcificadas aórticas. Linfonodo paraaórtico de 10 mm, Lóbulo tiroideo izquierdo con una lesión hipodensa de 3 mm. Hígado con numerosas lesiones hipodensas en parénquima, la mayor mide en segmento VIII, no se observa el lóbulo hepático izquierdo.
Impresión: Focos de condensación multifocales de predominio en lóbulos inferiores, por sus características morfológicas y de distribución posiblemente corresponde a combinación de DAA y neumonia organizada, sospechoso de toxicidad por everolimus. Las imágenes de bronquiolectasias pueden indicar algún grado de fibrosis en evolución. Lesiones focales hepáticas que pueden corresponder a metástasis.